Tomografía computada de tórax

Hallazgos:
Cánula de traqueostomía. Algunas secreciones en vía aérea por sobre la traqueostomía. La lesión masiforme - conglomerado adenopático paratraqueal derecho con áreas necróticas ha aumentado levemente de tamaño. Mide 69 mm x 59mm en sus ejes transversos máximos por 80 mm en su eje cefalocaudal y mantiene similar efecto de masa sobre las estructuras adyacentes, así como el posible compromiso infiltrativo de la pared esofágica, traqueal y bronquial derecha. Adenopatías necróticas mediastínicas sin cambios significativos. Se ha resuelto el derrame pleural bilateral y el compromiso atelectásico lobar inferior derecho. Menor compromiso atelectásico del lóbulo inferior izquierdo, persistiendo atelectasias subsegmentarias en segmentos basales. Los nódulos pulmonares descritos en estudio previo no muestran cambios significativos. Ateromatosis mixta aórtica y de troncos supraaórticos, sin cambios. Corazón de tamaño conservado. No han aparecido lesiones óseas destructivas. Catéter venoso central subclavio derecho con extremo distal insinuado en aurícula derecha. Sonda enteral avanzada al abdomen. Resto sin nuevos hallazgos.

Impresión:
Masa - conglomerado de adenopatías mediastínica derecha de aspecto neoplásico, que ha aumentado levemente de tamaño respecto a estudio previo. Resolución del derrame pleural bilateral y significativo menor compromiso atelectásico de lóbulos inferiores.